TOMOGRAFÍA COMPUTADA DE TÓRAX

HALLAZGOS:
Árbol traqueo-bronquial principal permeable. Leve engrosamiento bronquial difuso. Pulmones adecuadamente insuflados, sin imágenes de condensación. Se identifica múltiples imágenes nodulares sólidas no calcificadas, bilaterales, los más grandes de ellos se ubicada en los segmentos basal posterior de 8 mm (imagen 244) y en el segmento basal medial de 9 mm (imagen 286) ambos en el lóbulo inferior derecho y en el segmento apical del lóbulo inferior izquierdo de 10 mm de diámetro (imagen 156). No se identifica derrame pleural. Pericardio sin alteraciones. Corazón de tamaño normal. Grandes vasos mediastínicos de trayecto y calibre normales. No se observan linfonodos mediastínicos aumentados de tamaño. Esqueleto torácico sin lesiones traumáticas ni destructivas evidentes.

IMPRESIÓN:
Imágenes nodulates pulmonares bilaterales, inespecíficas.